Hallazgos: Válvula aórtica calcificada, con un calcio score de 996 UA. (Umbral para estenosis aórtica severa en hombres por sobre 2000 UA). El origen de las arterias coronarias es normal. El score de calcio coronario es de 386,5 UA. Las calcificaciones se identifican en las tres arterias coronarias principales, con mayor compromiso de la descendente anterior.
Impresión diagnóstica: Esclerosis cálcica de la válvula aórtica, con un score de calcio valvular aórtico de 996 UA, no sugerente de estenosis severa. Score de calcio coronario de 386,5 UA, entre los percentiles 50 y 75 para la edad.